Tomografía computada de tórax
Hallazgos: Árbol traqueo-bronquial principal permeable. Sin imágenes de condensación. Múltiples nódulos pulmonares sólidos de entre 3 y 11 mm, de distribución bilateral y al azar, de similar número y tamaño. A modo de ejemplo, los nódulos de mayor tamaño que se ubican en los segmentos posterior del LII (imagen 239, serie 1) de 9 mm, y posterior de LID (imagen 193) de 11 mm, no presentan sin cambios significativos. Superficies pleurales y pericardio sin alteraciones. Corazón de tamaño normal. Ateromatosis calcificada de la aorta y de arterias coronarias. Grandes vasos mediastínicos de calibre y trayecto normales. No se observan linfonodos mediastínicos aumentados de tamaño. Esqueleto torácico sin lesiones traumáticas ni infiltrativas evidentes. Hernia hiatal sin cambios.
Impresión diagnóstica: Metástasis pulmonares sin cambios significativos respecto a estudio previo. Ateromatosis aórtica y coronaria. Hernia hiatal.